Descripción de hallazgos: Tráquea y bronquios principales permeables. Pulmones bien insuflados, sin imágenes de condensación. Nódulos pulmonares de 5 mm (imagen 128). Superficies pleurales y pericardio sin alteraciones. Corazón de tamaño normal. Grandes vasos mediastínicos de trayecto y calibre normales. No se observan linfonodos mediastínicos mayores de 10 mm. Fractura de la novena costilla izquierda en su aspecto anterior, levemente desplazada. Moderada cantidad de líquido peritoneal. Riñones de tamaño y grosor parenquimatoso disminuido con quistes simples bilaterales.
Impresión: Fractura costal izquierda. Signos de enfermedad renal crónica. Líquido libre intraabdominal.